TC de tórax

Hallazgos:
Árbol tráqueo-bronquial principal permeable. Grandes vasos mediastínicos de trayecto y calibre normal. Ateromatosis cálcica aórtica. Pulmones bien insuflados, sin imágenes de condensación. Pequeños focos de patrón reticular asociado a bronquiolectasias por tracción en el segmento anterior del lóbulo medio y basal anteromedial del lóbulo inferior izquierdo, y focos aislados de bronquiloectasias en el segmento lateral del lóbulo medio y segmento anterior del lóbulo anterior . No se observa derrame pleural. No se observa linfonodos mediastínicos aumentados de tamaño. Corazón de tamaño normal.

Impresión:
Escasos focos de fibrosis aislada de aspecto inespecífico.